Informe de TC de tórax
Hallazgos: Árbol traqueo-bronquial principal. Leve enfisema centrolobulillar. Parénquima pulmonar sin imágenes de condensación. El nódulo en el segmento lateral del LM y el de 6 mm en el segmento basal posterior del LII se mantiene estables en cuanto su tamaño (imagen 165 y 189 respectivamente). Los otros nódulos pulmonares todos presentes en estudio previo también de similar tamaño. Superficie pleural y pericardio sin alteraciones. Corazón de tamaño normal. Grandes vasos mediastínicos de trayecto calibre normales. Se aprecia un defecto de llene de la vena cava inferior que corresponde a una lipomatosis. Adenopatía subaórtica de 12 mm presente en estudio previo (antes 11 mm). No se aprecian otras adenopatías su criterio tamaño. No observo lesiones óseas traumáticas ni destructivas. Cambios degenerativos de la columna vertebral. Nódulo tiroideo izquierdo hipodenso de 7 mm. Reservorio de catéter en región pectoral izquierda con extremo ubicado en vena cava superior.
Impresión: Control de cáncer de recto con estabilidad de los nódulos pulmonares. Adenopatía subaórtica sin cambios. Leve enfisema centrolobulillar.